HALLAZGOS: Vía aérea central permeable, de calibre conservado. Contenido hipodenso en los bronquios para los segmentos basales lateral y posterior del lóbulo inferior izquierdo. Enfisema centrolobulillar y paraseptal bilateral severo. No se identifican imágenes de condensación. No se identifican nódulos mayores de 4 mm. Atelectasias parciales de los segmentos basales posteriores y laterales de los lóbulos inferiores. Derrame pleural de moderada cuantía bilateral, con densidad de líquido. Vasos principales mediastínicos de trayecto y calibre conservado. Placas de ateroma en la aorta, algunas calcificadas. Calcificaciones parietales de la arteria subclavia izquierda y coronarias. Defecto de llene central y dilatación de rama subsegmentaria de la arteria pulmonar basal lateral del lóbulo inferior izquierdo, que podría corresponder a un trombo, en este examen contrastado no angiográfico. Corazón de tamaño conservado. No se identifican linfonodos mediastínicos aumentados de tamaño. Sonda esofágica con extremo distal en estómago. El esqueleto torácico no muestra lesiones destructivas.
IMPRESIÓN: Atelectasias parciales de los lóbulos inferiores, con signos de obstrucción bronquial a izquierda, posiblemente por secreciones. Derrame pleural bilateral moderado. Posible TEP subsegmentario basal izquierdo. Enfisema pulmonar. Ateromatosis aórtica, de vasos supraaórticos y coronaria.